Informe de TC de tórax
Hallazgos: Árbol tráqueo-bronquial principal permeable. No se observa focos de condensación. Mínimo enfisema centrolobulillar y una bula de 19 mm en el segmento superior del lóbulo inferior izquierdo. Nódulos subpleurales de 4 mm en los segmentos basal anterior del lóbulo inferior derecho (imagen 207) y basal lateral del mismo lóbulo (257). Nódulo sólido 3 mm en el segmento basal lateral del lóbulo inferior izquierdo (225). Superficies pleurales y pericardio sin alteraciones. Corazón de tamaño normal. Grandes vasos mediastínicos de calibre y trayecto normales. Placas calcificadas en las arterias coronarias y aórticas. Leve dilatación de arterias bronquiales desde la aorta descendente proximal, hasta 3,5 mm. No se observa linfonodos mediastínicos aumentados de tamaño. Esqueleto óseo sin lesiones destructivas evidentes. Aumento de tamaño tiroideo, con nódulos hipodensos bilaterales. Pequeña hernia hiatal por deslizamiento.
Impresión: Pequeños nódulos pulmonares bilaterales, inespecíficos. Mínimo enfisema pulmonar. Ateromatosis aorto-coronaria. Pequeña hernia hiatal. Bocio y nódulos tiroideos.